Tomografía computada de tórax

Hallazgos:
Vía aérea principal permeable. No se observa focos de condensación ni nódulos pulmonares de morfología sospechosa. Opacidades pulmonares bibasales de aspecto atelectásico. No se observa derrame pleural ni adenopatías mediastínicas. Pequeños nódulos hipodensos tiroideos bilaterales. Grandes vasos mediastínicos permeables y de calibre conservado. Corazón de tamaño normal, no se observa derrame pericárdico. No se observa lesiones óseas destructivas. Imagen esclerótica de la cabeza humeral derecha, posiblemente foco de enostosis.

Impresión:
Pequeños nódulos tiroideos.